ANTECEDENTES:
Síncope. Obs tromboembolismo pulmonar.

DESCRIPCIÓN DE HALLAZGOS:
Defectos de llene en arterias lobares y segmentarias derechas, y segmentarias en el pulmón izquierdo compatible con trombos. El tronco de la arteria pulmonar aumentada de calibre, mide 34 mm. Corazón aumentado de tamaño a expensas de las cavidades derechas. La relación VD - VI es mayor de 1. Desviación del septo interauricular a izquierda. Aorta torácica de trayecto y calibre normal. Linfonodos hiliares y mediastínicos sin alteraciones. No se observan focos de condensación ni derrame pleural. Hernia diafragmática posterior izquierda con ascenso de riñón y asas intestinales. Imagen nodular ovalada y homogénea adyacente a la glándula suprarrenal izquierda que puede corresponder a un bazo accesorio. Estructura ósea sin lesiones destructivas o infiltrativas.

IMPRESIÓN DIAGNÓSTICA:
Compatible con tromboembolismo pulmonar lobar y segmentario. Sobrecarga ventricular derecha. Hernia diafragmática posterior izquierda.